TC DE TÓRAX

DESCRIPCIÓN DE HALLAZGOS:
Cambios cicatriciales y bronquiectasias sin variaciones al comparar con estudio anterior. El nódulo de 3 mm basal izquierdo no presenta variaciones. No han aparecido otros nódulos. Leve enfisema y pequeños quistes enfisematosos sin variaciones. No se observa derrame pleural. Grandes vasos mediastínicos y corazón sin cambios. Linfonodos mediastínicos y supraclaviculares izquierdos levemente aumentados de tamaño, sin variaciones al comparar con estudios previos. No se identifican lesiones óseas.

IMPRESIÓN:
Examen sin hallazgos sugerentes de diseminación de su enfermedad en el tórax. Linfonodos mediastínicos y supraclaviculares izquierdos sin cambios significativos.